INFORME DE TC DE TÓRAX
HALLAZGOS: Árbol traqueo bronquial principal permeable. Cambios post quirúrgicos en relación a lobectomía inferior izquierda. No se observan focos de condensación. Nódulos pulmonares y opacidades nodulares bilaterales, la mayor de 10 mm en língula, que no han presentado cambios significativos respecto a estudios previos. No se observan nuevos nódulos. Persiste derrame pleural laminar a izquierdo residual. No se observa neumotórax. Grandes vasos mediastínicos de trayecto y calibre normales. Corazón de tamaño normal. No se observa derrame pericárdico. No se observan linfonodos mediastínicos aumentados de tamaño.
IMPRESIÓN DIAGNÓSTICA: Nódulos pulmonares bilaterales de naturaleza indeterminada, sin cambios significativos respecto a examen previo. Resto del examen sin variaciones.